INFORME DE TC DE TÓRAX

HALLAZGOS:
Tráquea y bronquios principales permeables. Existe un extenso foco de condensación que compromete el lóbulo inferior izquierdo, cuya caracterización se ve limitada, pues no se usó medio de contraste endovenoso, en estas condiciones se advierte que han disminuido de tamaño las áreas de cavitación en el espesor de esta condensación. Persisten áreas parcheadas de relleno alveolar bronquiales en ambos campos, sin variación significativa. Persiste derrame pleural izquierdo de leve cuantía. Derrame pericárdico laminar. Adenopatías mediastínicas sin variación significativa. No hay neumotórax ni neumomediastino. Resto del examen sin variación.

IMPRESIÓN DIAGNÓSTICA:
Disminución de tamaño de las áreas de cavitación en el foco de condensación del lóbulo inferior izquierdo, el resto del examen no ha variado significativamente.